TC de tórax
Hallazgos: Examen técnicamente adecuado, con buena opacificación de la arteria pulmonar y sus ramas. No se observan defectos de llene en el árbol arterial pulmonar compatibles con trombos. Tronco de la arteria pulmonar de 20 mm de diámetro. Cámaras cardiacas de tamaño conservado, con relación VD/VI < 1. No se observa engrosamiento ni derrame pericárdico. Abombamiento del septo interauricular a derecha, sin criterios de aneurisma. Grandes vasos mediastínicos sin alteraciones significativas. No se observan linfonodos mediastínicos ni hiliares aumentados de tamaño. No se observa engrosamiento ni derrame pleural. Árbol traqueo-bronquial principal permeable. Pulmones adecuadamente insuflados. No se observan focos de condensación. No se observan nódulos pulmonares mayores de 5 mm. Atelectasias subsegmentarias en los segmentos basales de ambos hemicampos pulmonares. Esqueleto torácico sin lesiones traumáticas ni infiltrativas evidentes.
Impresión: Examen sin evidencia de tromboembolismo pulmonar. Atelectasias subsegmentarias bibasales.